Tomografía computada de tórax

Hallazgos:
Vía aérea central permeable. Estructuras vasculares mediastínicas de trayecto y calibre normales. No se observa linfonodos mediastínicos aumentados de tamaño. Corazón de tamaño normal. Pericardio fino. No se observan signos de enfermedad pulmonar intersticial. No se observa foco de condensación. Pequeño nódulo sólido de 5 mm de diámetro (imagen 121), en el plano de la cisura menor, posiblemente linfonodo intrapulmonar. Superficie pleural lisa.

Impresión:
Sin evidencia de enfermedad pulmonar intersticial.